TOMOGRAFÍA COMPUTADA DE TÓRAX

DESCRIPCIÓN DE HALLAZGOS:
Árbol traqueobronquial principal permeable. Parénquima pulmonar regularmente insuflado, sin imagen de condensación ni nódulos. Banda de atelectasia en ambas bases pulmonares, mayor a izquierda. Derrame pleural izquierdo laminar, no se demostró masa pleural. No observo derrame pericárdico. Corazón y grandes vasos de calibre y trayecto normal, moderada ateromatosis cálcica aórtica. Compromiso metastásico difuso del esqueleto visible caracterizado por esclerosis, y engrosamiento con densidad de partes blandas perivertebral y en arcos costales.

IMPRESIÓN:
Extenso compromiso metastásico óseo difuso. Leve derrame pleural izquierdo. Ateromatosis cálcica aórtica.